Informe de TC de tórax

Hallazgos:
Aorta torácica de calibre y trayecto conservados en todos sus segmentos. Medidas de la aorta: Segmento Medida (mm) Anillo valvular aórtico 25 Porción sinusal 27 Unión sino-tubular 22 Aorta ascendente proximal 25 Aorta ascendente distal 24 Arco aórtico transverso 19 Arco aórtico distal 19 Istmo 17 Aorta descendente 16 Aorta infradiafragmática 15 Aorta a la altura del tronco celíaco 15 Aorta a la altura de la arteria mesentérica superior 14 Aorta a la altura de las arterias renales 13 Aorta infrarrenal 13 Tronco de la arteria pulmonar de 20 mm de diámetro. Corazón de tamaño normal. Linfonodos mediastínicos de tamaño normal. Superficies pleurales y pericardio sin alteraciones. Se identifica neumomediastino entre el esófago y la aorta torácica, que va disecando y ascendiendo por los vasos supraaórticos, predominantemente a izquierda, comprometiendo hasta el cuello a nivel de C7. Árbol traqueo-bronquial principal permeable. Pulmones adecuadamente insuflados, sin imágenes de condensación ni nódulos. Esqueleto torácico sin lesiones.

Impresión:
Neumomediastino, cuyo origen no es posible precisar.